Tomografía computada de tórax

Hallazgos:
Vía aérea central principal permeable. No identifico imágenes de condensación. Han aparecido numerosos pequeños nódulos pulmonares peribronquiales en el segmento basal posterior y superior del lóbulo inferior derecho que miden hasta 8 mm.(imagen 182) . También se observa un pequeño foco nodular centro radiolúcido de 12 mm en el mismo segmento (imagen 193). Nódulo pulmonar poligonal de 5 mm en segmento basal posterior del lóbulo inferior izquierdo (imagen 163), que no estaba presente en estudio previo. No se aprecian otros nuevos nódulos pulmonares en los restantes lóbulos. Calcificación pleural basal derecha, bandas parenquimatosas retractiles en lóbulo superior derecho e imagen pseudonodular apical asociado a bronquiectasias y pérdida de volumen sin cambios, posiblemente cicatriciales. Corazón de tamaño normal. Pericardio fino, sin derrame. No se observa derrame pleural. Grandes vasos mediastínicos de calibre conservado. No identifico adenopatías en mediastino ni axilares. Alteración difusa de la densidad ósea, con numerosas imágenes hipodensas mal definidas en cuerpos vertebrales y esternón, que no han variado significativamente.

Impresión diagnóstica:
Nódulos pulmonares peribronquiales en lóbulo inferior derecho que por sus características pueden tener un origen inflamatorio infeccioso como primera posibilidad. Dado antecedentes de neoplasia conocida, sugiere controlar evolución en 6 a 8 semanas. Atelectasias y bronquiectasias de aspecto cicatricial del lóbulo superior derecho. Alteración difusa de la densidad ósea, con algunas imágenes hipodensas mal definidas de naturaleza indeterminada.